Informe de TC de tórax

Descripción de hallazgos:
Tráquea y bronquios permeables, de calibre conservado. Parénquima de estructura normal, sin focos de condensación ni nódulos sospechosos. Superficies pleurales normales. Grandes vasos del mediastino de trayecto y calibre normal. Corazón de tamaño normal. En el mediastino anterior, lateralizado a izquierda se observa una masa de 6,4 x 5,7 cm de diámetro en los ejes transversal y AP respectivamente, de estructura heterogénea, con áreas de menor densidad en su interior visibles luego del uso de contraste endovenoso. Esta lesión contacta con la arteria pulmonar, sin signos de invasión. Rechaza pequeñas estructuras vasculares vecinas. En el mediastino superior se observa una adenopatía de 9 mm de diámetro menor. No se observan otros ganglios aumentados de tamaño. No se observan adenopatías cervicales, supraclaviculares o axilares. No se observan lesiones óseas. Esteatosis hepática. Tiroides de estructura heterogénea.

Impresión:
Masa de mediastino anterior que puede corresponder a un linfoma, Indispensable estudio histológico.